Hallazgos:
Árbol traqueo bronquial principal permeable. Campos pulmonares sin imágenes de condensación ni nódulos pulmonares de aspecto sospechoso. No se observan imágenes de derrame pleural. Pericardio fino. Corazón de tamaño normal. Grandes vasos mediastínicos son de trayecto y calibre conservado. Pequeñas placas de ateroma en arco aórtico. Linfonodos hiliares y mediastínicos son de tamaño normal. No se observan lesiones infiltrativas ni traumáticas en esqueleto torácico. Calcificación de cartílagos costales. Cambios post quirúrgicos de cirugía bariátrica. Clips quirúrgicos de colecistectomía.

Impresión:
Ateromatosis aortica.